Tomografía computada de tórax

Hallazgos:
Vía aérea principal permeable. La masa del lóbulo superior izquierdo, se mantienen de similar tamaño con respecto a examen previo, tanto a nivel aórtico como adyacente al hilio pulmonar y su extensión al mediastino. Ha aumentado la retarcción adyacente a la lesión principal, lo que provoca retracción de la cisura y disminución de tamaño del lóbulo superior izquierdo. Se han resuelto las opacidades en vidrio esmerilado. Respecto al examen previo ha disminuido de tamaño el nódulo del lóbulo medio, midiendo actualmente 4 mm (previo 5 mm.) y no se observa el nódulo basal antero-medial del lóbulo inferior izquierdo. Arteria pulmonar de calibre normal a nivel del tronco y sin variaciones. Aorta permeable y de calibre normal. Como variante anatómica la arteria subclavia derecha tiene un origen aberrante con curso retro-esofágico. Corazón de tamaño normal. No observo linfonodos hiliares ni mediastínicos a derecha mayores de 10 mm. No se observa derrame pleural ni neumotórax. Reservorio de quimioterapia con catéter subclavio izquierdo, con extremo en vena cava superior.

Impresión:
Estabilidad de tamaño de masa pulmonar izquierda respecto a examen previo. Aumento de retracción pulmonar en relación a la lesión principal con aspecto de cambios post.-actínico. Nódulo pulmonar, de menor tamaño que en examen previo.